Tomografía computada de tórax
Hallazgos: Se obtiene contraste suficiente de la arteria pulmonar. No se observa imágenes sugerentes de trombo. Tronco de la arteria pulmonar de calibre normal. Relación VD/VI menor a 1. No se observa derrame pleural. Árbol tráqueo-bronquial principal permeable. Aorta de trayecto y calibre normal. Fina banda atelectasica en el lobulo inferior derecho. No se observa derrame pleural. No se observa linfonodos mediastínicos aumentados de tamaño. Corazón de tamaño normal.
Impresión diagnóstica: Examen negative para tromboembolia pulmonar.